Tomografía computada de tórax
Hallazgos: Vía aérea principal permeable. No se observa focos de condensación ni nódulos pulmonares sospechosos. Tampoco hay evidencia de derrame pleural ni pericárdico. Corazón de tamaño normal. Grandes vasos mediastínicos de calibre normal. Placa de ateroma hipodensa aórtica en el arco, de superficie irregular. No se observa linfonodos mediastínicos aumentados de tamaño. Esqueleto torácico sin lesiones infiltrativas. Hernias diafragmáticas posteriores bilaterales con contenido adiposo. Aumento difuso de tamaño de la glándula tiroides.
Impresión: Ateromatosis aórtica. Bocio leve.